INFORME DE TC DE TÓRAX
HALLAZGOS: Tráquea y bronquios principales permeables. Leve engrosamiento focal en la pared antero lateral izquierda de la tráquea, sin cambios. Persiste ascenso del hemidiafragma izquierdo, con atelectasia parcial del lóbulo inferior ipsilateral y desviación mediastínica derecha, sin variación significativa. No se observa focos de condensación. Las opacidades de aspecto cicatricial en región apical del lóbulo superior izquierdo no muestran cambios. Han aumentado de tamaño algunos nódulos, en particular, el de mayor tamaño ubicado en la región central de los segmentos basales del lóbulo inferior derecho mide actualmente 19 x 24 mm en sus diámetros axiales principales y determina obstrucción bronquial y atelectasia del segmento basal lateral. También se observa leve aumento de tamaño de los nódulos en segmentos anterior de lóbulo superior derecho de 10 mm (imagen 141, antes 9 mm), en segmento posterior del lóbulo superior derecho de 9 mm ( imagen 144, antes 8 mm) y en segmento superior del lóbulo inferior derecho de 7mm (imagen 184, antes 6 mm). Los restantes nódulos pulmonares no muestran aumento significativo de tamaño con respecto a control previo. No han aparecido nuevos nódulos pulmonares mayores de 5 mm. No se observa derrame pleural. Pericardio sin alteraciones. Corazón de tamaño normal. Grandes vasos mediastínicos de trayecto y calibre normales. Placas hipodensas en aorta tóracica, con escasas calcificaciones. No se observan linfonodos mediastínicos aumentados de tamaño. Linfonodo de morfología redondeada de 8 mm en la región supraclavicular izquierda. Esqueleto torácico sin lesiones traumáticas ni infiltrativas evidentes.
IMPRESIÓN DIAGNÓSTICA: Metástasis pulmonares bilaterales, algunas de leve mayor tamaño respeto estudio previo. La lesión nodular de la región central de los segmentos basales del lóbulo inferior derecho, también presenta aumento de tamaño. Los restantes nódulos pulmonares permanecen de similar tamaño. Persiste el ascenso diafragmático izquierdo, con el aspecto de parálisis frénica. Ateromatosis aórtica.